Tomografía computada de tórax

Hallazgos:
Tronco de la arteria pulmonar adecuadamente contrastado y permeable, mide 3 cm de diámetro. Defectos de llene a nivel de las ramas para los segmentos superior y anterior del lóbulo superior derecho, para los segmentos basales del lóbulo inferior derecho, para el segmento anterior del lóbulo superior izquierdo y basal lateral del lóbulo inferior izquierdo. Corazón de tamaño normal. No se observan trombos intracavitarios y la relación ventrículo derecho/izquierdo es menor que uno. Aorta severamente elongada y tortuosa, presenta placas de ateroma mixtas, de contornos irregulares y grosor mayor a 4 mm y una dilatación sacular nivel del istmo. Árbol tráqueo-bronquial principal permeable. Bronquiectasias en el segmento apical del lóbulo superior derecho. Opacidad en vidrio esmerilado a nivel del lóbulo medio. No se observa derrame pleural ni pericárdico. No se observa linfonodos mediastínicos aumentados de tamaño.

Impresión:
Examen compatible con tromboembolismo pulmonar bilateral, sin signos de sobrecarga ventricular derecha. Aorta elongada con severa ateromatosis. Bronquiectasias del lóbulo superior derecho.